TC de tórax

Descripción de hallazgos:
Traquea y bronquios principales permeables y de calibre normal. No se observan adenopatias mediastínicas. Corazón de tamaño normal sin derrame pericardico. Aorta y arteria pulmonar permeables y de calibre normal. Campos pulmonares moderadamente expandidos, sin imagen de condensación, con fenómenos atelectasicos en ambas bases en relación a derrame pleural bilateral de mayor cuantía a derecha.